Hallazgos:
Artefacto por movimiento respiratorio, que disminuye la calidad de imagen. Adecuado contraste de la arteria pulmonar y sus ramas. No se observa defectos de llenado sugerentes de trombos. Tronco arterial pulmonar de calibre normal, mide 26 mm. Corazón aumentado de tamaño por dilatación de las cámaras izquierdas, el VI mide aproximadamente 60 mm de diámetro. Mínima cantidad de líquido pericárdico. Calcificaciones en arterias coronarias. Aorta de calibre normal, con calcificaciones parietales. Derrame pleural bilateral moderado, con extensión intracisural a izquierda, con densidad de agua. No se observaron adenopatías según criterio de tamaño. Vía aérea principal permeable. Atelectasia de gran parte de los lóbulos inferiores y de la língula. Opacidades en vidrio esmerilado peribroncovasculares en los lóbulos superiores, algo mayor a derecha. Engrosamiento septal liso y del intersticio axial pulmonar bilateral. Sin lesiones óseas de carácter agresivo. Nódulo suprarrenal izquierdo de 23 mm, de baja densidad, pudiera corresponder a un adenoma.

Impresión:
Sin evidencia de tromboembolismo pulmonar. Derrame pleural bilateral moderado. Signos de congestión pulmonar. Vidrio esmerilado peribroncovascular en lóbulos superiores, que puede ser inflamatorio o estar en contexto de edema. Dilatación de cámaras cardíacas izquierdas. Ateromatosis aortocoronaria.